Tomografía computada de tórax

Descripción de hallazgos:
Vía aérea principal permeable, pequeño traqueocele posterolateral derecho, secreciones en el lumen de la tráquea y bronquio fuente derecho. Leve engrosamiento difuso de las paredes bronquiales. Leve enfisema pulmonar paraseptal y centrolobulillar bilateral. Densidades micronodulares en vidrio esmerilado en los lóbulos superiores centrolobulillares, posiblemente bronquiolitis respiratoria relacionada con hábito tabáquico, No se observan focos de condensación. Nódulo pulmonar sólido de 6 mm en el segmento apical del lóbulo superior derecho (43), con fina calcificación circunferencial periférica. No se observa derrame pleural. Pequeñas cisura accesoria en la língula, como variante anatómica. Leve aumento difuso de tamaño de la glándula tiroides. Grandes vasos mediastínicos de calibre normal. Calcificaciones parietales aórticas y en troncos supraaórticos. Corazón de tamaño normal, calcificaciones coronarias. No se observa derrame pericárdico. No se observan adenopatías. Fracturas del segundo al séptimo arcoss costales anteriores derechos y del cuarto al sexto izquierdos, con signos de consolidación avanzada. No se observan lesiones óseas de carácter agresivo. Acentuada dilatación de vía biliar intra y extrahepática y adenopatías retroperitoneales, concordante con el antecedente clínico. Lesión exofítica de aspecto quístico renal izquierda, con calcificaciones finas periféricas.

Impresión diagnóstica:
Nódulo pulmonar del lóbulo superior derecho, de naturaleza indeterminada. Enfisema pulmonar. Ateromatosis aortocoronaria y de troncos supraaórticos. Fracturas costales bilaterales. Bocio difuso.